TOMOGRAFÍA COMPUTADA DE TÓRAX

DESCRIPCIÓN DE HALLAZGOS:
Árbol traqueo-bronquial principal permeable. Leve engrosamiento bronquial. Retículo subpleural bilateral con leve predominio en los lóbulos inferiores, asociado a escasas bronquiolectasias por tracción. No se observa panal. Leve enfisema pulmonar de predominio paraseptal. No se observa condensaciones ni nódulos sospechosos. Superficies pleurales y pericardio sin alteraciones. Corazón de tamaño normal. Grandes vasos mediastínicos de trayecto y calibre normales. Calcificaciones parietales de la aorta y origen de vasos supraaórticos. No se observa linfonodos mediastínicos aumentados de tamaño. Esqueleto torácico sin lesiones infiltrativas o traumáticas. Hernia hiatal por deslizamiento. Quistes renales izquierdos, de hasta 6 cm.

IMPRESIÓN DIAGNÓSTICA:
Enfermedad pulmonar difusa, con escasos elementos de fibrosis, con patrón de posible UIP. Leve enfisema pulmonar. Ateromatosis de la aorta. Hernia hiatal. Quistes renales izquierdos.